TC DE TÓRAX

HALLAZGOS:
Árbol traqueo-bronquial principal permeable. Pulmones adecuadamente insuflados, sin imágenes de condensación ni nódulos mayores de 4 mm. Superficies pleurales y pericardio sin alteraciones. Corazón de tamaño normal. Grandes vasos mediastínicos de trayecto y calibre normales. Placas de ateroma calcificadas en arterias coronarias. No se observa linfonodos mediastínicos aumentados de tamaño. Tejido tímico en mediastino anterior. Esqueleto torácico sin lesiones traumáticas ni infiltrativas evidentes. Pequeña hernia diafragmática posterior derecha de contenido adiposo, sin signos de complicación actual. Algunos divertículos en marco colónico, sin signos de complicación.

IMPRESIÓN DIAGNÓSTICA:
Ateromatosis cálcica de arterias coronarias. Tejido tímico en mediastino anterior, pudiera corresponder a hiperplasia tímica.